Tomografía computada de tórax
Hallazgos: Árbol traqueo-bronquial principal permeables. No han aparecido focos de condensación. Persisten los múltiples nódulos sólidos de distribución aleatoria, localizados en todos los lóbulos pulmonares, de similar tamaño, sin cambios significativos a el mayor mide 7 mm, ubicado en el segmento apical del lóbulo superior derecho (imagen 119). Líquido pleural laminar izquierdo. No se observa pericárdico. Corazón de tamaño normal. Grandes vasos mediastínicos de calibre conservado. Se ha retirado catéter venoso izquierdo y se ha instalado catéter venoso de inserción periférica derecho con extremo distal en vena cava superior. No se observa linfonodos mayores de 10 mm. En esqueleto torácico no se observa lesiones óseas destructivas. Pequeña calcificación retrocrural derecha de 5 mm, inespecífica. Ginecomastia bilateral.
Impresión diagnóstica: Estabilidad de los múltiples nódulos pulmonares bilaterales.